Hallazgos: Árbol traqueo-bronquial principal permeable. No se observan imágenes de condensación ni nódulos sospechosos. Bandas atelectásicas subpleurales bibasales. Superficies pleurales y pericardio sin alteraciones. Silueta cardíaca de tamaño normal. Grandes vasos mediastínicos de de trayecto calibre normales. No se observan linfonodos mediastínicos ni hiliares aumentadas tamaño. Pequeña lesión esclerótica en el arco posterior de la sexta costilla derecha, inespecífica. No se observan otra lesiones óseas traumáticas ni destructivas. Nódulo tiroideo derecho heterogéneo, de 12 mm de eje mayor. Catéter venoso central derecho con extremo distal en vena cava superior.
Impresión: Examen sin evidencia de diseminación. Nódulo tiroideo derecho.